Tomografía computada de tórax

Hallazgos:
Examen limitado por artefacto de movimiento, con buena opacificación de la arteria pulmonar y sus ramas. Se identifican defectos de llene endovasculares, compatibles con trombos, en la rama arterial para el lóbulo inferior, rama para el segmento lateral del lóbulo medio y rama para el segmento basal lateral del lóbulo inferior, sin signos de infarto pulmonar ni de sobrecarga ventricular derecha. El tronco de la arteria pulmonar presenta un calibre normal, midiendo 26 mm de diámetro. La relación VD/VI es mayor 1. Ambos valores en rango normal. Adenopatía paracardiaca de 7 mm y adyacente a la traquea en la región superior de 9 mm. Corazón de tamaño normal. Superficies pleurales y pericardio sin alteraciones. Árbol traqueo-bronquial principal permeable. Pulmones adecuadamente insuflados, sin imágenes de condensación ni nódulos. Esqueleto torácico sin lesiones de aspecto agresivo. Nódulo tiroídeo izquierdo hipodenso de 10mm.

Impresión diagnóstica:
Hallazgos compatibles con tromboembolismo pulmonar agudo segmentario y subsegmentario derecho, con signos de sobrecarga ventricular derecha. Nódulo tiroídeo izquierdo.